Tomografía computada de tórax
Hallazgos: Árbol tráqueo-bronquial principal permeable. Al comparar las imágenes con estudio anterior, las condensaciones que se distribuían en forma difusa, periférica, bilateral y en áreas peribroncovasculares, actualmente se observan en regresión, son de menor tamaño, y reemplazadas por focos de vidrio esmerilado. Persisten algunas áreas de relleno alveolar, líneas intraparenquimatosas y septos de distribución peribroncovascular. Leve neumotórax izquierdo con tubo de drenaje pleural hacia el receso costofrénico anterior. Leve derrame pleural derecho y laminar izquierdo. Adenopatías mediastínicas paratraqueal inferior izquierda, paraaórtica izquierda y paraesofégica, la mayor de ellas paratraqueal inferior izquierda que mide hasta 11 mm. Corazón aumentado de tamaño, a expensas del ventrículo izquierdo, sin derrame pericárdico. Defecto de llene de la vena yugular interna derecha que puede corresponder a pequeño trombo. Catéter venoso central ingresando por vena subclavia derecha con su extremo distal en vena cava superior. Calcificaciones aórticas y coronarias. Cambios degenerativos de la columna dorsal.
Impresión: Compromiso alveolar multifocal de menor cuantía que estudio previo, considerar neumonía organizada en evolución. Mínimo derrame pleural bilateral. Leve neumotórax izquierdo. Adenopatías mediastínicas, inespecíficas. Signos de trombosis de vena yugular interna derecha. Ateromatosis aórtica y coronaria.